Informe de TC de tórax

Descripción de hallazgos:
Adecuada opacificación de arteria pulmonar y ramas principales. No se observa defecto de llene sugerente de trombo en arteria pulmonar ni ramas principales. Tronco de arteria pulmonar a nivel de la bifurcación mide 2.8 cm. Aorta torácica y vasos supraaórticos permeables de configuración habitual. Corazón de forma y tamaño normales. Relación VV-VI menor a 1. No se observa derrame pericárdico. Traquea y bronquios principales permeables, de calibre conservado. Pulmones bien insuflados, no se observa focos de condensación ni derrame pleural. Se realiza adquisición para una adecuada caracterización de las bases pulmonares, incidentalmente se observa numerosas lesiones focales hipervasculares (debido a que adquisición asemeja fase arterial de TC de abdomen), distribuidas en forma difusa en el hígado, la de mayor tamaño mide 2.1 cm en el lóbulo hepático derecho. Algunos linfonodos mediastínicos paratraqueales de hasta 9 mm.

Impresión:
Examen negativo para TEP. Incidentalmente lesiones hipervasculares hepáticas, de estimarse clínicamente necesario se sugiere RM de hígado con contraste para mejor caracterización.